TC DE TÓRAX
HALLAZGOS: Examen limitado por artefacto de movimiento respiratorio. Tubo de traqueostomía Árbol traqueo-bronquial principal permeable. Escasas secreciones bronquiales a nivel de la traqueal superior. Opacidades apicales pulmonares bilaterales, de aspecto residual, sin cambios. Pequeñas bullas subpleurales apicales. Con respecto estudio previo se ha resuelto el derrame pleural bilateral, y han disminuido significativamente la atelectasia de ambos lóbulos inferiores, persistiendo bandas parenquimatosas en ambas bases. No se observa opacidades pulmonares nuevas. Corazón de tamaño normal. Pericardio fino. Grandes vasos mediastínicos de trayecto conservados. Ateromatosis parcialmente cálcica aórtica de mayor cuantía en arco aórtico. Catéter venoso central subclavio derecho con extremo distal insinuado en vena cava superior. No se observa linfonodos mediastínicos aumentados de tamaño. Sonda enteral con extremo distal en estómago Esqueleto torácico sin lesiones traumáticas ni infiltrativas. Clips quirúrgicos en lecho vesicular.
IMPRESIÓN: Resolución del derrame pleural con disminución significativa de las atelectasias basales con respecto a estudio previo. Resto sin cambios.